Informe de TC de tórax

Hallazgos:
Vía aérea principal permeable. No se observa imágenes de condensación. Pequeños nódulos pulmonares bilaterales calcificados, benignos. No se observa neumotórax ni derrame pleural. Grandes vasos mediastínicos de trayecto y calibre conservados. Corazón de tamaño normal. Extensas calcificaciones en arterias coronarias. No se identifican linfonodos mediastínicos mayores de 10 mm. Solución de continuidad de 11 mm en el esternón discal de márgenes escleróticos.

Impresión diagnóstica:
Ateromatosis cálcica de arterias coronarias.